Tomografía computada de tórax
Hallazgos: Examen técnicamente adecuado, con buena opacificación de la arteria pulmonar y sus ramas. Defectos de llene en el árbol arterial pulmonar compatibles con trombos en ramas segmentarias para el segmento apical del lóbulo superior derecho, basal posterior derecha y segmentaria basal posterior del lóbulo inferior izquierdo. Tronco de la arteria pulmonar de 24 mm de diámetro. Cámaras cardiacas de tamaño conservado, con relación VD/VI < 1. Grandes vasos mediastínicos sin alteraciones. No se observan linfonodos mediastínicos aumentados de tamaño. Superficies pleurales y pericardio sin alteraciones. Árbol traqueo-bronquial principal permeable. Leve enfisema paraseptal y centro lobulillar. Fenómenos hipoventilatorios bibasales. Esqueleto torácico sin lesiones.
Impresión diagnóstica: Tromboembolismo pulmonar bilateral de ramas segmentarias segmentarias apical del LSD, basal posterior derecha y segmentaria basal posterior del LII, sin signos de hipertensión pulmonar ni sobrecarga ventricular. Leve enfisema paraseptal.